INFORME DE TC DE TÓRAX

HALLAZGOS:
Examen técnicamente adecuado, con buena opacificación de la arteria pulmonar y sus ramas. No se observan defectos de llene endovasculares en el árbol arterial pulmonar compatibles con trombos. Tronco de la arteria pulmonar de 28 mm de diámetro. Relación VD/VI < 1. Ambos valores en rango normal. Grandes vasos mediastínicos sin alteraciones, presentan placas ateromatosis calcificadas Linfonodos mediastínicos de tamaño normal. Corazón de tamaño normal. Superficies pleurales y pericardio sin alteraciones. Árbol traqueo-bronquial principal permeable. Pulmones adecuadamente insuflados, sin imágenes de condensación Se observan nodulo calcificado de 5 mm en el lóbulo superior segmento anterior derecho y otro de 2 mm en el lóbulo inferior del segmento basal posterior derecho Defectos de diafragamaticos posteriores bilaterales con densidad de grasa, el mayor de 35 mm a izquierda Esqueleto torácico sin lesiones. Dilatacion de via biliare extrahepatica de 10 mm en el coledoco intrapancreatico sin un factor evidente Porciones visibles de los riñones se observan bien situados, de forma y tamaño normales y con adecuado grosor del parénquima. Lesiones quísticas bilaterales la mayor en el tercio inferior del riñon izquierdo que mide 29 mm , sin calcificaciones ni tabiques

IMPRESIÓN:
Examen sin evidencias de tromboembolismo pulmonar Pequeñas Hernias Bochdalek bilaterales sin signso de complicacion Quistes renales bilaterales de aspecto simple